Tomografía computada de tórax
Hallazgos: Adecuado contraste de la arteria pulmonar y sus ramas. Dilatación y defectos de llene hipodensos en la rama pulmonar derecha distal y en las ramas segmentarias del lóbulo superior, medial del lóbulo medio y del lóbulo inferior, así como en la língula y segmentos basales anteromedial y posterior del lóbulo inferior izquierdo, compatibles con trombos. Otros defectos subsegmentarios en el lóbulo superior izquierdo. Tronco de la arteria pulmonar de calibre normal, mide 20 mm. Corazón de tamaño normal, no se observa derrame pericárdico. Aorta torácica permeable de calibre normal. Leve dilatación de arterias bronquiales derechas. No se observa adenopatías ni derrame pleural. Vía aérea principal permeable. No se observa condensaciones ni nódulos pulmonares de carácter sospechoso. Sin lesiones óseas de carácter agresivo.
Impresión diagnóstica: Tromboembolismo pulmonar bilateral lobar derecho y segmentario bilateral, sin signos de sobrecarga ventricular derecha.